TC de tórax

Hallazgos:
Persiste engrosamiento parietal del esófago, de aspecto tumoral, en sus tercios medio y distal, comprometiendo una longitud aproximada de 7 cm en el eje cráneo-caudal, con escasa delimitación respecto al tejido adiposo periesofágico. En comparación con examen previo, se observa aumento de tamaño de un linfonodo paraesofágico con calcificaciones puntiformes a la altura de la vena pulmonar superior izquierda, el cual mide 10 mm (en examen previo medía 4 mm). Persiste linfonodo subcarinal parcialmente calcificado de 10 mm (en estudio previo medía también 10 mm). Pulmones bien insuflados, sin imágenes de condensación ni nódulos sospechosos. Calcificaciones parietales finas en el arco aórtico. Esqueleto torácico sin alteraciones significativas.

Impresión:
Control ca. de esófago con leve aumento de tamaño de linfonodo paraesofágica. Resto del examen sin cambios significativos respecto a control previo.